Tomografía computada de tórax

Hallazgos:
Árbol tráqueo-bronquial principal permeable. No hay condensación ni nodulos solidos mayores de 4 mm No se observa derrame pleural Corazón de tamaño normal Grandes vasos mediastínicos de trayecto y calibre normal.Aorta ascendente mide 28 mm , descendente 20 mm y tronco de la pulmonar 23 mm No se observa linfonodos mediastínicos aumentados de tamaño. No se observan lesion oseas ( falta reconstrucción sagital)

Impresión:
Tomografia computada de torax sin hallazgos patologicos significativos